HALLAZGOS: Se logra adecuado contraste a nivel de arteria pulmonar y ramas segmentarias. Dudoso defecto de llene sugerente de trombo, que compromete las ramas segmentarias de la arteria del segmento lateral del LII. Nódulo sólido pulmonar de base pleural del segmento basal lateral izquierdo, de 28 x 14 mm. Adyacente se observa una banda densa de 17 x 6 mm. Finas bandas atelectásicas que comprometen el segmento basal lateral del LII. Arteria pulmonar a nivel de la bifurcación de calibre normal, mide 26mm. Cámaras cardiacas de tamaño normal, sin desviación de septo y con relación VD/VI menor a 1. Discreto engrosamiento pericárdico. Árbol tráqueo-bronquial principal permeable. Nódulo solido de 3 mm, subpleral, en el segmento anterior del LID. Nódulo solido de 4mm en el segmento lingular. Grandes vasos mediastínicos de trayecto y calibre normal. No se observa derrame pleural. No se observa linfonodos mediastínicos aumentados de tamaño.
IMPRESIÓN: Dudoso imagen de trombo en ramas subsegmentarias del LII. Nódulo pulmonar periférico del lóbulo inferior izquierdo. Por su tamaño debe considerarse la posibilidad de lesión neoplásica. Desde el punto de vista de la imágenes puede complementarse estudio con TC contrastada, con protocolo de NPS. Nódulos sólidos bilaterales, de naturaleza indeterminada. Discreto engrosamiento pericárdico.